TC de tórax
Hallazgos: Árbol traqueo-bronquial principal permeable. Contenido hipodenso laminar en tráquea superior, probablemente impactación mucosa. Leve dilatación bronquial central bilateral, sin cambios. No se observa focos de condensación. Nódulo subpleural de 5 mm en el segmento lateral del lóbulo medio (imagen 191), sin cambios, de aspecto no agresivo. Nódulo calcificado de 3 mm en la língula, benigno. Superficies pleurales y pericardio sin alteraciones. Corazón de tamaño normal. Calcificaciones coronarias y aórticas. Grandes vasos mediastínicos de calibre normal, permeables. No se observa linfonodos mediastínicos aumentados de tamaño. Esqueleto torácico sin lesiones traumáticas ni destructivas.
Impresión: Examen sin evidencias de diseminación intratorácica. Ateromatosis aorto - coronaria.